DESCRIPCIÓN DE HALLAZGOS: Examen técnicamente adecuado, con buena opacificación de la arteria pulmonar y sus ramas. No se observa defectos de llene en el árbol arterial pulmonar compatibles con trombos. Tronco de la arteria pulmonar de 22 mm de diámetro. Cámaras cardiacas de tamaño conservado, con relación VD/VI < 1. Pequeña calcificación parietal del tronco arterial braquiocefálico. No se observan linfonodos mediastínicos aumentados de tamaño. Superficies pleurales y pericardio sin alteraciones. Árbol traqueo-bronquial principal permeable. Pulmones adecuadamente insuflados, sin imágenes de condensación. Pequeño nódulo sólido subpleural de 4 mm en el segmento anterior del lóbulo superior izquierdo (imagen 111), inespecífico. No se observa nódulos de morfología sospechosa. Fracturas costales antiguas del primer al decimo arcos costales izquierdos y del primer y segundo arcos costales derechos. Divertículo duodenal en el segmento distal de la primera porción, sin signos de complicación. Varios cálculos calcificados en el seno renal izquierdo.
IMPRESIÓN: Sin evidencias de tromboembolismo pulmonar. Fracturas antiguas costales bilaterales.